Descripción de hallazgos:
Árbol traqueobronquial principal permeable. Finas bandas atelectásicas bibasales y en língula. No se observa focos de condensación. No han aparecido nódulos pulmonares sospechosos. No se observa derrame pleural ni pericárdico. Corazón de tamaño normal. Grandes vasos mediastínicos de trayecto y calibre conservados. Algunas placas ateromatosas hipodensas en aorta descendente. No se observan linfonodos mediastínicos ni axilares aumentados de tamaño. La lesión esclerótica del 7° arco costal anterior derecho ya conocida, no presenta cambios significativos. Pequeño foco de enostosis del 3° cuerpo vertebral.

Impresión diagnóstica:
Lesión costal derecha, sin cambios significativos respecto a estudio previo. Leve ateromatosis aórtica.